Hallazgos:
Vía aérea principal permeable. Tubo traqueal con extremo distal de 19 mm de la carina. Foco de condensación y atelectasia de parte del LID. Atelectasia completa del lóbulo inferior izquierdo. Derrame pleural bilateral leve derecha y moderado izquierda, con densidad cercana al agua. No se observa neumotórax. Grandes vasos mediastínicos permeables. Escasas calcificaciones aórticas. El tronco arteria pulmonar mide hasta 31 mm. Corazón de tamaño conservado. Calcificaciones coronarias. No se observa derrame pericárdico. Linfonodos mediastínicos menores de 10 mm. Linfonodo hiliar derecho de 10 mm. Catéter central derecho con extremo distal en vena cava superior. Esqueleto torácico sin lesiones destructivas.

Impresión diagnóstica:
Derrame pleural bilateral, mayor a izquierda. Foco de condensación y atelectasia del LID. Atelectasia lobar inferior izquierda. Leve aumento de calibre del tronco de la arteria pulmonar. Ateromatosis aortocoronaria.